Informe de TC de tórax

Hallazgos:
Examen limitado por artefacto de movimiento de la paciente. Árbol tráqueo-bronquial principal permeable. En el lóbulo inferior izquierdo se aprecian opacidades centrolobulillares que confluyen formando pequeños focos de relleno alveolar aislados. No se identifican imágenes de condensación. Banda atelectásica apical izquierda, de aspecto cicatrizal. Atelectasia del segmento anterior de lóbulo superior y segmento medio del lóbulo medio derecho y subsegmentarias bibasales. No se observa derrame pleural ni neumotórax. Se observan algunos linfonodos mediastínicos calcificados, de aspecto residual. Grandes vasos mediastínicos de trayecto y calibre normal. Corazón de tamaño normal. Leve derrame pericárdico. Placas de ateroma calcificados en aorta torácica y ramas supraaorticas.

Impresión:
Atelectasia del segmento anterior de lóbulo superior y segmento medio del lóbulo medio derecho. Opacidades centrolobulilalres y pequeños focos de relleno alveolar en el lóbulo inferior izquierdo, inespecíficos. Pueden estar en un contexto infeccioso-inflamatorio. Leve derrame pericárdico